INFORME DE TC DE TÓRAX
HALLAZGOS: Tráquea y bronquios principales permeables, de calibre conservado. Corazón de tamaño normal. No se identifica derrame pericárdico. No se observan adenopatías mediastínicas. Leve dilatación de la aorta ascendente, con un diámetro transverso de 4,4 cm. Aorta descendente de calibre normal. La arteria pulmonar presenta un diámetro de 23 mm, en límite normal. En el parénquima pulmonar se identifican áreas de vidrio esmerilado en el segmento superior y en el segmento basal lateral del lóbulo inferior izquierdo, con pequeñas bronquiectasias cilíndricas. No identifico derrame pleural ni neumotórax. Lesiones de aspecto quístico renales bilaterales de hasta 2,8 cm.
IMPRESIÓN: Dilatación de la aorta ascendente. Área de vidrio esmerilado en el lóbulo inferior izquierdo de naturaleza inespecífica, pudiesen estar en el contexto de un cuadro inflamatorio-infeccioso. Lesiones de aspecto quístico renal bilateral.